TC DE TÓRAX

HALLAZGOS:
Tubo traqueal de traqueostomía a 42 mm de la carina. Atelectasias pasivas subsegmentarias. Bronquiectasias en el lóbulo superior derecho. Pequeños focos de relleno alveolar, opacidades nodulares e imágenes de aspecto quístico, sin cambios. Han disminuido las áreas descritas previamente en vidrio esmerilado, en el LID y perihiliares del LM. Se ha instalado un tubo de drenaje izquierdo. El derrame pleural ha izquierda a disminuido, y actualmente es leve. Neumotórax marginal izquierdo. Leve hidroneumotórax a derecha, de leve mayor cuantía, actualmente, con componente intracisural. El neumomediastino es moderado y persiste el aumento de atenuación del tejido adiposo. Ha disminuido de tamaño la colección anterior y las colecciones periesofágicas. Persiste una colección en relación a la aorta descendente que se extiende hasta la crura diafragmática, de 10 mm de grosor. Se han instalado dos tubos de drenaje a derecha. Uno de los tubos a derecha, avanza por el espacio pleural posterior derecho y asciende hacia el mediastino, a la derecha del esófago, con su extremo distal hasta el nivel de C2. El segundo tubo instalado a derecha ingresa al tórax algo más anterior, recorre el espacio pleural derecho por su aspecto anterior con su extremo distal en el mediastino anterior a nivel de la unión manubrio-esternal. Corazón de tamaño normal. Derrame pericárdico leve. Linfonodos mediastínicos de hasta 10 mm paratraqueales bilaterales, sin cambios. Catéter venoso central subclavio izquierdo con extremo distal en vena cava superior. Leve-moderado enfisema de partes blandas de la pared torácica a derecha, de similar cuantía. Esqueleto torácico sin lesiones traumáticas ni infiltrativas evidentes. Sonda enteral avanzada al estomago.

IMPRESIÓN DIAGNÓSTICA:
Control de mediastinitis. Disminución de tamaño de las colecciones mediastínicas anterior derecha y periesofágica. Disminución del compromiso alveolar derecho. Leve hidroneumotórax a derecha, de similar cuantía. Disminución del derrame pleural izquierdo. Neumotórax marginal. Resto sin variaciones significativas.